Hallazgos:
Artefacto de movimiento respiratorio, que degrada la calidad de la imagen. Vía aérea principal permeable, con algunas secreciones en el lúmen de la tráquea. Engrosamiento bilateral de las paredes bronquiales. No se observa focos de condensación. Tenue opacidad en vidrio esmerilado con pequeñas bronquiolectasias por tracción en la periferia del segmento posterior del lóbulo superior derecho. Nódulo pulmonar mixto de 14 mm, en el segmento lingular inferior, el componente sólido presenta contornos lobulados y mide aproximadamente 8 mm. Dos nódulos calcificados periféricos en el pulmón izquierdo de hasta 6 mm y pequeños nódulos menores de 3 mm en el lóbulo inferior izquierdo. No se observa derrame pleural. Aorta de calibre conservado, con extensas placas de ateromas calcificadas parietales y en troncos supraaórticos. Corazón de tamaño conservado, también con extensas calcificaciones en las arterias coronarias. Leve cantidad de líquido pericárdico. Linfonodos mediastínicos de tamaño normal. Aspecto heterogéneo de la glándula tiroides.

Impresión:
Nódulo pulmonar mixto lingular de naturaleza indeterminada. Se sugiere control tomográfico en 3 meses para evaluar persistencia. Severa ateromatosis cálcica aortocoronaria y de troncos supraaórticos.